Informe de TC de tórax

Hallazgos:
Persiste atelectasia completa del lóbulo inferior izquierdo y del lóbulo medio. El bronquio intermedio, así como los bronquios segmentarios y subsegmentarios de dichos lóbulos persisten ocupados por contenido hipodenso compatible con secreciones. Atelectasia parcial del lóbulo inferior izquierdo, sin signos de obstrucción bronquial. Derrame pleural bilateral moderado, mayor a derecha, algo mayor que en examen previo. Adelgazamiento de la pared ventricular izquierda en la región apical, con un fino foco hipodenso subendocardico, de aspecto secuelar isquémico. Persisten algunos signos de congestión pulmonar. Leve engrosamiento parietal concéntrico del tronco arterial braquiocefálico derecho, que se extiende a la AC común derecha, de aspecto inflamatorio. Catéter yugular izquierdo con extremo distal en tronco venoso braquiocefálico izquierdo. Resto del examen sin cambios significativos.